Antecedentes clínicos: Trombofilia, ascenso diafragmático izquierdo, ¿secuelas?. Se compara con tomografía de 2013.
Descripción de hallazgos: Vía aérea principal permeable. Leve ascenso diafragmático izquierdo. No se observa focos de condensación. Nódulo pulmonar sólido bilobulado de 7 mm en el segmento anterior de LSI (imagen 49), que previamente medía 6 mm. Bandas parenquimatosas periféricas bibasales de aspecto residual, mayores a izquierda, presentes en estudio previo. Líquido laminar pleural bibasal. Grandes vasos mediastínicos de calibre conservado. Corazón de tamaño normal. Linfonodos mediastínicos de tamaño normal. Esqueleto torácico sin lesiones destructivas.
Impresión diagnóstica: Nódulo pulmonar izquierdo sin variaciones significativas de tamaño. Cambios de aspecto secuelar pleuropulmonares bibasales.